Informe de TC de tórax

Descripción de hallazgos:
Árbol traqueo-bronquial principal permeable. Opacidades de aspecto atelectásico basal bilateral. Corazón de tamaño normal. Grandes vasos mediastínicos sin alteraciones. Linfonodos mediastínicos de tamaño normal. Tiroides de tamaño aumentado, con un diámetro anteroposterior de 25 mm

Impresión:
Opacidades de aspecto atelectásico subsegmentario basal bilateral. Bocio.